TC de tórax
Descripción de hallazgos: Árbol tráqueo-bronquial principal permeable. Secreciones en la traquea. Se aprecia relleno alveolar en segmentos basales de lóbulo inferior izquierdo y otra mas pequeña en el LID, compatibles con atelectasias pasivas. Múltiples nódulos pulmonares sólidos, el mayor de 8 mm en língula y uno de 7 mm en segmento lateral del lóbulo medio. Derrame pleural bilateral mayor a izquierda. Grandes vasos mediastínicos de trayecto y calibre normal. Corazón de tamaño normal. Se observan linfonodos aumentados de tamaño, uno de 15 mm paracardiaco anterior y uno de 10 mm en cadena mamaria izquierda. En cortes abdominales se observa hepatoesplenomegalia, con algunas imágenes hipodensas hepáticas de difícil caracterización por este examen. Además se aprecian numerosas adenopatías retroperitoneales, en portahepático y tronco celiaco.
Impresión diagnóstica: Adenopatía paracardíaca y de la cadena mamaria izquierda. Derrame pleural bilateral mayor a izquierda asociado a atelectasias bibasales pasivas. Nódulos pulmonares de naturaleza indeterminada.